TC DE TÓRAX
DESCRIPCIÓN DE HALLAZGOS: Traquea con morfología en vaina de sable, hallazgo visualizado en casos de EPOC. Bronquios principales permeables con algunas secreciones en su lumen. Engrosamiento de las paredes bronquiales. Pulmones bien insuflados, sin imágenes de condensación. Nódulos centrolobulillares en vidrio esmerilado en lóbulos superiores y algunas opacidades parcheadas en vidrio esmerilado en ambas bases. Nódulos sólidos bilaterales, el mayor en el segmento anterior del lóbulo superior izquierdo mide 6,5 mm. No se observa derrame pleural. No se observa linfonodos mediastínicos aumentados de tamaño. Corazón de tamaño normal. Pericardio sin lesiones. Grandes vasos mediastínicos de trayecto y calibre normal. Placas ateromatosas calcificadas aorto coronarias.
IMPRESIÓN DIAGNÓSTICA: Signos inflamatorios bronquiales y de enfermedad pulmonar difusa relacionada al tabaco (DIP o RBILD). Nódulos pulmonares bilaterales de naturaleza indeterminada. Ateromatosis aorto coronaria.